Descripción de hallazgos: Arbol tráqueo bronquial principal permeable. No se observan focos de condensación. Bandas atelectásicas en lóbulo medio y lóbulo inferior izquierdo. Se observa un nódulo sólido de 5 mm en la cisura menor (imagen 116 serie 1). Superficies pleurales y pericardio sin alteraciones. Corazón de tamaño normal. Grandes vasos mediastínicos de trayecto y calibre conservados. No se observa linfonodos mediastínicos aumentados de tamaño. Algunas placas calcificadas parietales en aorta ascendente y cayado aórtico. Esqueleto torácico sin lesiones traumáticas ni infiltrativas evidentes. Espondilosis dorsal. Pequeña hernia hiatal por deslizamiento. Nódulo basal en cuadrante externos de mama derecha, posiblemente un linfonodo.
Impresión diagnóstica: Nódulo cisural derecho, con mayor probabilidad un hallazgo benigno. Hernia hiatal.